TC de tórax
Descripción de hallazgos: Examen técnicamente adecuado, con buena opacificación de la arteria pulmonar y sus ramas. No se observan defectos de llene en el árbol arterial pulmonar compatibles con trombos. Tronco de la arteria pulmonar de 25 mm de diámetro. Cámaras cardiacas de tamaño conservado, con relación VD/VI < 1. No se identifica derrame pericárdico. Grandes vasos mediastínicos de trayecto y calibre normales. Catéter venoso central yugular bilateral, ambos con sus extremos distales en los troncos braquiocefálicos ipsilaterales. No se observan linfonodos mediastínicos aumentados de tamaño. Leve derrame pleural derecho, no visualizado en estudio previo. Árbol traqueo-bronquial principal permeable. Tubo endotraqueal con extremo a 56 mm de la carina. Pulmones adecuadamente insuflados. Aumento de la densidad de las opacidades pulmonares que comprometen todos los segmentos, con aparición de grandes focos condensantes en segmentos anteriores de los lóbulos superiores y en porciones declive de ambas bases pulmonares, se han hecho evidentes elementos de organización. Esqueleto torácico sin lesiones traumáticas ni infiltrativas evidentes. Sonda enteral con extremo distal infradiafragmático.
Impresión diagnóstica: Examen sin evidencias de tromboembolismo pulmonar. Progresión de las opacidades pulmonares. Leve derrame pleural derecho.